Hallazgos: Árbol traqueo-bronquial principal permeable. Pulmones adecuadamente insuflados, sin imágenes de condensación ni nódulos sospechosos. Pequeño nódulo adosado a la superficie pleural (cisura mayor) de 6 mm de diámetro, con aspecto de linfonodo intrapulmonar. Superficies pleurales y pericardio sin alteraciones. Corazón de tamaño normal. Grandes vasos mediastínicos de trayecto y calibre normales. Arteria pulmonar mide 27 mm. No se observan linfonodos mediastínicos aumentados de tamaño. Esqueleto torácico sin lesiones.
Impresión: Pequeño nodulo pulmonar con aspecto de linfonodo intrapulmonar.